Informe de TC de tórax
Hallazgos: Examen técnicamente adecuado, con buena opacificación del tronco arteria pulmonar y sus ramas. Defectos de llene completo en ramas arteriales para los segmentos apical, anterior y posterior del lóbulo superior derecho, así como para los segmentos basal posterior, lateral y anterior del lóbulo inferior derechos. Otros defectos subsegmentarios se identifican en lóbulo medio y segmento anterior del lóbulo inferior derechos. Defecto de llene central en ramaa subsegmentarias para el segmento anterior del lóbulo superior izquierdo, y otros dudosos defectos subsegmentarios en língula y segmento anteromedial del lóbulo inferior izquierdo. El tronco de la arteria pulmonar aumentado significativamente de calibre, actualmente mide hasta 29 mm versus 22 mm en estudio previo. Restantes grandes vasos mediastínicos de trayecto calibre normal. Corazón de tamaño normal, con relación VD/VI <1. No se observa derrame pericárdico. No se observa adenopatías hiliares ni mediastínicas. Vía aérea central permeable. No se observan focos de condensación ni nódulos sospechosos. Leve derrame pleural bilateral, de leve mayor cuantía respecto estudio previo asociado a atelectasia pasiva del parénquima pulmonar adyacente. Se ha instalado catéter epicutáneo derecho con extremo distal en vena cava superior. Se retirado el catéter yugular derecho. No se observa lesiones óseas destructivas. Significativa disminución de enfisema de partes blandas con la pared torácica. Moderada ascitis en los segmentos evaluables de abdomen.
Impresión diagnóstica: Tromboembolismo pulmonar multisegmentario bilateral de aspecto agudo, con significativo aumento de calibre del tronco arterial pulmonar respecto a estudio previo, que puede estar en contexto de hipertensión pulmonar, sin dilatación ventricular derecha. Leve derrame pleural bilateral, de mayor cuantía respecto a estudio previo.